TC de tórax

Hallazgos:
Árbol traqueo-bronquial principal permeable. No se observan focos de condensación. Nódulos sólidos de 2 mm en el segmento anterior del lóbulo superior derecho (imagen 150), uno de 6 mm en el segmento lateral del lóbulo medio (imagen 181) y otro de 3 mm en el segmento lingular inferior (imagen 192), no han presentado cambios significativos. No han aparecido nuevos nódulos sospechosos. Nódulos de 4 mm de aspecto poligonal en el segmento posterior de lóbulo superior derecho (imagen 98) y otro de 3 mm intercisural izquierdo (imagen 161), compatible con linfonodos intrapulmonares, sin cambios respecto a estudio previo. Superficies pleurales y del pericardio sin alteraciones. Corazón de tamaño normal. Grandes vasos mediastínicos de trayecto y calibre conservados. No se observan linfonodos mediastínicos mayores de 10 mm. En el esqueleto torácico no se observan lesiones traumáticas ni destructivas.

Impresión diagnóstica:
Control nódulos pulmonares bilaterales sin cambios significativos.